HALLAZGOS:
Examen técnicamente adecuado, con buena opacificación de la arteria pulmonar y sus ramas. No se observan defectos de llene en el árbol arterial pulmonar compatibles con trombos. Tronco de la arteria pulmonar de 33 mm de diámetro. Corazón aumento de tamaño, con relación VD/VI < 1. Pequeña cantidad de líquido pericárdico. Grandes vasos mediastínicos sin alteraciones. Vena hemiácigos accesoria. Reflujo del medio de contraste hacia venas hepáticas. Linfonodos paraaórticos y paratraqueales aumentados de tamaño. No se observa derrame pleural. Tráquea y bronquios principales permeables. Engrosamiento peribroncovascular, septal liso difuso bilateral y de las cisuras asociado a opacidades centrolobulillares en vidrio esmerilad. Hallazgos compatibles con edema. No se aprecian imágenes de condensación. Esqueleto torácico sin lesiones traumáticas ni destructivas evidentes.

IMPRESIÓN:
Examen sin evidencia de tromboembolismo pulmonar. Cardiomegalia y signos de edema pulmonar. Dilatación del tronco de la arteria pulmonar.